Tomografía computada de tórax
Antecedentes clínicos: CA de ovario.
Hallazgos: Tráquea y bronquios permeables, de calibre conservado. Parénquima pulmonar sin focos de condensación o nódulos sospechosos. Leve derrame pleural marginal bilateral. En el lado izquierdo con signos de tabicación siguiendo hacia superior el aspecto posterolateral de la pleura. Banda atelectásicas subsegmentarias en las regiones inferiores de ambos pulmones. Aorta torácica y arteria pulmonar de calibre conservado. Corazón de tamaño normal. No se observan adenopatías hiliares o mediastínicas. Linfonodos cervicales inferiores y axilares normales. Estructura ósea sin lesiones destructivas o infiltrativas.
Impresión: Derrame pleural leve bilateral. Bandas atelectásicas basales. Aterosclerosis aórtica.